Tomografía computada de tórax
Hallazgos: Tortuosidad del trayecto de la tráquea, secundario a hipercifosis dorsal. Árbol traqueo bronquial principal permeable. No se observa imágenes de condensación ni nódulos pulmonares sospechosos. Panalización periférica, heterogénea, con predominio en lóbulo inferior derecho y escaso retículo subpleural, mayor que en estudio previo. Sin áreas de vidrio esmerilado. Superficies pleurales y pericardio sin alteraciones. Corazón de tamaño aumentado. Ateromatosis coronaria. Tortuosidad de la aorta y de los vasos supraaórticos, con placas parcialmente calcificadas. Leve dilatación del tronco de la arteria pulmonar, mide 31 mm. Linfonodo hiliar izquierdo prominente, sin cambios. No se observan adenopatías mediastínicas, hiliares ni axilares. Esqueleto torácico sin lesiones óseas de aspecto agresivo. Hipercifosis de la columna a dorsal, asociado a cambios degenerativos y acuñamiento de algunos cuerpos vertebrales.
Impresión diagnóstica: Enfermedad pulmonar fibrótica con patrón de neumonía intersticial usual. Ateromatosis aortocoronaria.